Hallazgos: La válvula aórtica de morfología tricúspide. No se observa alteraciones parietales de aorta torácica; troncos supraaórticos de origen convencional, permeables. Placas de ateroma parcialmente calcificadas aorticas. Los diámetros de la aorta son: Anillo: 25 x 17 mm. Región sinusal: 29 x 26 x 30 mm. Unión sinotubular: 28 x 29 mm. Aorta ascendente tubular: 36 x 35 mm. Arco aórtico: 29 x 31 mm. Aorta descendente proximal: 32 x 35 mm Unión toracoabdominal: 32 x 29 mm. Persiste flap de disección, con falsa luz completamente permeable, el rasgo se extiende desde el istmo aórtico hasta la aorta infrarrenal, sin cambios en la extensión respecto a examen previo. El diámetro máximo del segmento comprometido por disección se encuentra en la aorta descendente torácica proximal y es de 35 mm, sin variaciones significativas respecto a estudio previo. No hay compresión significativa de la luz verdadera. La disección presenta algunos pequeños puntos de reentrada, sin cambios. Arterias coronarias de origen convencional, con algunas placas de ateroma. Vía aérea principal permeable. Discreto engrosamiento bronquial difuso y algunas dilataciones bronquiolares en los lóbulos inferiores. Nódulos pulmonares sólidos derechos estables en número y tamaño, el mayor de 6 mm en segmento basal lateral del lóbulo inferior. No se observa linfonodos mediastínicos aumentados de tamaño, algunos calcificados. No se observa lesiones óseas traumáticas ni infiltrativas. Costillas cervicales bilaterales, como variante anatómica. Calcificaciones mamarias.
Impresión: Control de disección aórtica tipo B crónica, sin cambios significativos. Nódulos pulmonares sólidos derechos de naturaleza indeterminada, estables. Ateromatosis aortocoronaria.